TC DE TÓRAX
HALLAZGOS: Árbol traqueo-bronquial principal permeable. Tubo traqueal a 50 mm de la carina. Focos de relleno alveolar multifocal bilateral. Atelectasias bibasales, mayor a izquierda. Incontables pequeños nódulos centrolobulillares, la mayoría de ellos con densidad en vidrio esmerilado, más numerosas en las regiones medias e inferiores. Leve derrame pleural bilateral. Pericardio sin alteraciones. Corazón de tamaño normal. Ateromatosis cálcica de arterias coronarias. Grandes vasos mediastínicos de trayecto y calibre normales. Ateromatosis cálcica de aorta torácica. Linfonodos mediastínicos paratraqueales izquierdos de hasta 10 mm. Esqueleto torácico sin lesiones traumáticas ni infiltrativas evidentes. Catéteres venosos bilaterales, con extremo distal en vena cava superior. Sonda lateral con extremo distal en estómago.
IMPRESIÓN DIAGNÓSTICA: Múltiples focos de relleno alveolar y nódulos centrolobulillares concordantes con patología infecciosa de base. Leve derrame pleural bilateral. Atelectasias bibasales, mayor a izquierda. Ateromatosis aorto coronaria.